Hallazgos: Tráquea permeable. Ocupación del lumen del bronquio intermedio, bronquio del lóbulo medio e inferior derecho por material denso, posiblemente secreciones. Condensación y atelectasia global del lóbulo inferior derecho y lóbulo medio. Aumento de grosor de las paredes bronquiales e impactación mucosa de bronquios segmentarios y subsegmentarios en el lóbulo superior derecho. Pequeño foco de relleno alveolar en segmento anterior del lóbulo superior derecho. Moderado derrame pleural bilateral mayor a derecha. Corazón de tamaño normal. Pericardio sin alteraciones. Grandes vasos mediastínicos de trayecto y calibre normales. Placas ateromatosas calcificadas. No se observan linfonodos mediastínicos aumentados de tamaño. Fractura por aplastamiento del cuerpo vertebral D5 , D6 y D10. Fractura de la primera, segunda y tercera costilla izquierda. Fractura del tercio proximal del cuerpo esternal.
Impresión: Obstrucción del bronquio intermedio con condensación y atelectasia de los lóbulos medio e inferior. Moderado derrame pleural mayor a derecha. Fractura esternal, costales superiores izquierdas y de cuerpos vertebrales D5, D6 y D10..